Informe de TC de tórax

Descripción de hallazgos:
Se ha instalado un tubo traqueal, con extremo distal a 32 mm en la carina. Vía aérea principal permeable, con obstrucción parcial del bronquio lobar inferior derecho por secreciones. Leve engrosamiento bronquial e impactaciones mucosas en la vía aérea distal. Enfisema paraseptal leve y trazas de centroacinar. Atelectasia parcial de lóbulos inferiores de predominio derecho, mayor a estudio previo. No se observa imágenes de condensación ni nódulos sospechosos. Leve a moderado derrame pleural bilateral, de mayor cuantía a derecha y menor extensión a izquierda. Grandes vasos mediastínicos permeables. Tronco de la arteria pulmonar de calibre normal, con dilatación de sus ramas principales, sin cambios. Ateromatosis aórtica. Corazón de tamaño normal. Ateromatosis de vasos coronarios. No se observa derrame pericárdico. Aumento de la extensión craneocaudal de los cambios inflamatorios mediastínicos. En particular, en la región periesofágica del mediastino posterior, se identifica colección líquida anfractuosa que mide aproximadamente 110 x 22 x 40 mm en los ejes cefalocaudal, anteroposterior y transverso, respectivamente asociada a aumento de densidad del tejido adiposo adyacente, extendiéndose hasta el nivel de la crura diafragmática derecha. No se observa neumomediastino. No se observan linfonodos mediastínicos mayores de 10 mm. Drenaje cervical inferior izquierdo con extremo distal retroesofágico superior. Catéter central subclavio izquierdo con extremo distal en vena innominada. Aumento de volumen y densidad de las partes blandas cervicales inferiores, con algunas burbujas de gas, la que determina compresión filiforme de la vena yugular interna derecha. Sonda enteral con extremo distal infradiafragmático. Líquido laminar perihepático.

Impresión:
Control de mediastinitis descendente, con aumento de los cambios inflamatorios y colección líquida en el mediastino posterior. Derrame pleural bilateral, de mayor cuantía a derecha y menor a izquierda respecto a estudio previo. Resto del estudio sin cambios significativos.